TC de tórax
Hallazgos: Examen limitado por artefacto de movimiento respiratorio y adquisición en espiración. Vía aérea principal permeable, con engrosamiento difuso de las paredes bronquiales. Focos de relleno alveolar de distribución periférica y peribroncovascular en los segmentos anterior y posterior del lóbulo superior derecho, basal anterior del lóbulo inferior derecho, anterior y apicoposterior del lóbulo superior izquierdo y superior del lóbulo inferior izquierdo, asociados a opacidades nodulares centrolobulillares poco definidas bilaterales. No se observan ni derrame pleural. Mínimo engrosamiento pleural liso basal derecho, posiblemente en contexto de derrame pleural resuelto. Grandes vasos mediastínicos de calibre normal, con calcificaciones aórticas. Origen aberrante de la arteria subclavia derecha como variante anatómica, con curso retroesofágico. Corazón de tamaño normal. No se observa derrame pericárdico. Linfonodos mediastínicos de tamaño normal. Pequeña hernia hiatal por deslizamiento. Incurvación escoliótica de columna dorsal de convexidad izquierda. Focos de enostosis en cuerpos vertebrales dorsales.
Impresión: Focos de relleno alveolar y opacidades nodulares centrolobulillares bilaterales, que impresionan de origen inflamatorio infeccioso. Ateromatosis aórtica. Pequeña hernia hiatal.